TC DE TÓRAX

HALLAZGOS:
Artefacto de movimiento respiratorio, que degrada la calidad de la imagen. Vía aérea principal permeable. No se observa focos de condensación. Atelectasias subsegmentarias bibasales. Nódulos pulmonares bilaterales sólidos de distribución al azar, de distintos tamaños, el mayor de 22 mm en segmento basal posterior del lóbulo inferior derecho. Además destaca la presencia de un nódulo mixto de 30 mm en el segmento anterior del lóbulo superior derecho, con broncograma aéreo, cuyo componente sólido mide aproximadamente 23 mm. Opacidades de relleno alveolar nodulares en los segmentos anteriores de los lóbulos superiores. No se observa derrame pleural. Grandes vasos mediastínicos de trayecto y calibre conservados. Leve dilatación de cámaras cardiacas derechas. Linfonodos retrocrurales derechos de 11 mm. Linfonodos hiliares a derecha de hasta 10 mm. Acuñamiento del cuerpo vertebral T11. Imagen de aspecto quístico polilobulada en relación al proceso uncinado del páncreas de aproximadamente 46 mm, con algunos septos que realzan, asociada a dilatación de la vía biliar intra y extrahepática, incluyendo el conducto de Wirsung. Lesión sólida de aspecto neoplásico en el polo inferior del riñón izquierdo. Aumento de la densidad del tejido adiposo mesentérico, múltiples adenopatías intraabdominales y leve cantidad de líquido libre peritoneal.

IMPRESIÓN:
Nódulos pulmonares bilaterales compatibles con implantes secundarios. Adenopatías hiliares y retrocrurales derechas. Aplastamiento vertebral de T11. Lesión quística pancreática de aspecto neoplásico asociada a leve dilatación de la vía biliar. Tumor renal izquiedo de aspecto neoplásico, posiblemente CCR. Signos de carcinomatosis peritoneal. Cardiomegalia leve.